Tomografía computada de tórax
Antecedentes: Estenosis aórtica, evaluación preoperatoria.
Hallazgos: Vía aérea principal permeable. No se observa focos de condensación ni nódulos pulmonares de morfología sospechosa. Nódulo completamente calcificado en el lóbulo medio, benigno. Trazas de enfisema centrolobulillar. Superficie pleural lisa, sin derrame. Dilatación sacular del arco aórtico, alcanza el vaso a este nivel un diámetro máximo de 33 mm. No se observa placas de ateroma calcificadas en la aorta ascendente tubular, sólo finas placas en la parcialmente calcificadas en el arco y aorta descendente distal. Corazón de tamaño normal. No se observa derrame pericárdico. Linfonodos mediastínicos normales. Esqueleto torácico sin lesiones, sin destructivas. La distancia mínima entre el pericardio y la tabla interna del esternón es de 4 mm, medido a nivel del VD.
Impresión: Aneurisma sacular del arco aórtico. Leve ateromatosis aórtica.